TC DE TÓRAX

HALLAZGOS:
Vía aérea central principal permeable. Numerosos focos de condensación bilaterales de distribución predominantemente periférica y hacia el aspecto posterior de ambos campos pulmonares. También se observan opacidades en vidrio esmerilado y engrosamiento liso de los septos de similar distribución. No identifico nódulos pulmonares sospechosos. Superficies pleurales y pericardio sin alteraciones. Corazón de tamaño normal. Grandes vasos mediastínicos de calibre y trayecto conservados. Tronco de la arteria pulmonar de 24 mm. Adenopatías hiliares derechas y subcarinales de hasta 12 mm, posiblemente reactivas. Pequeña hernia hiatal por deslizamiento. Esqueleto torácico sin lesiones agresivas evidentes.

IMPRESIÓN DIAGNÓSTICA:
Hallazgos altamente sugerentes de neumonía COVID 19.